Tomografía computada de tórax
Descripción de hallazgos: Extenso derrame pleural a izquierda y de moderada cuantía a derecha. Atelectasia y condensación global del lóbulo inferior izquierdo. Árbol traqueo bronquial principal permeable. Condensación laminar periférico en el parénquima del lóbulo inferior derecho, posiblemente por atelectasia pasiva, secundaria al derrame. Las estructuras vasculares mediastínicas no presentan alteraciones. No se observan linfonodos mediastínicos aumentados de tamaño. Trombosis del tronco venoso braquiocefálico. Circulación colateral hacia la vena cava superior. Cámaras cardíacas de tamaño normal. No se observa derrame pericárdico. Lesiones de aspecto cicatricial en el lóbulo superior derecho.